Descripción de hallazgos:
Examen técnicamente adecuado, con buena opacificación de la arteria pulmonar y sus ramas. No se identifican defectos de llene en el árbol arterial pulmonar compatible con trombos. La rama para el segmento anterior del lóbulo superior derecho se identifica de leve menor calibre. El tronco de la arteria pulmonar mide 30 mm. Cavidades cardíacas de tamaño conservado, con relación VD/ VI menor a 1. Se ha instalado marcapasos bicameral ni con electrodos continuos con sus extremos distales aurícula y ventrículo derechos. Grandes vasos mediastínicos de trayecto calibre normal. Algunas calcificaciones parietales en el arco aórtico. No se identifican linfonodos mediastínicos ni hiliares mayores de 10 mm. Superficie pleural y pericárdica sin alteraciones evidentes. Tráquea y bronquios principales permeables. No han aparecido focos de condensación pulmonar. Atelectasias subsegmentarias bibasales, lingulares y en el lóbulo medio. Trazas de enfisema centrolobulillar de predominio lóbulos superiores, estable. Nódulo pulmonar del segmento basal posterior del lóbulo inferior izquierdo de 6 mm, con algunas calcificaciones y áreas de menor densidad que puede ser reflejar contenido adiposo, sin cambios (imagen 245). Secuelas de fracturas del aspecto posterior del 8º, 9º y 10º arcos costales derechos. Espondilosis dorsal.

Impresión:
Estudio sin evidencia de de tromboembolismo pulmonar. Bandas atelectásicas bibasales. Nódulo pulmonar del lóbulo inferior izquierdo, de aspecto inespecífico. Puede corresponder a un hamartoma pulmonar. Sin cambios. Leve enfisema pulmonar. Secuelas de fracturas costales en arcos posteriores derechos.